Tomografía computada de tórax

Hallazgos:
Árbol tráqueo bronquial principal permeable. Nódulo subsólido en segmento anterior del lóbulo superior izquierdo, mide 6 mm (imagen 104). Nódulo sólido en segmento superior de lóbulo inferior derecho de 4 mm. (imagen 120). Los nódulos descritos ya visibles en examen previo, estables. Granuloma calcificado de 2 mm. en segmento apical del lóbulo inferior derecho. No observo nuevos nódulos pulmonares sospechosos. Superficie pleural y pericardio sin alteraciones. Corazón de tamaño normal. Grandes vasos mediastínicos de trayecto y calibre normales. El tronco de la arteria pulmonar mide 21 mm. No observo linfonodos mediastínicos mayores a 10 mm. Imagen de partes blandas adyacente a la cadena mamaria derecha no presenta variaciones. Gruesas calcificaciones en la mama derecha adyacente al colgajo. Esqueleto torácico con múltiples lesiones hipodensas y algunas escleróticas, que impresionan implantes secundarios, sin cambios con respecto al estudio previo

Impresión:
Metástasis óseas, sin cambios con respecto a estudio previo. Lesión de partes blandas adyacente a vasos mamarios derechos también sin variaciones.